Hallazgos:
Vía aérea principal permeable. No se identifica focos de condensación ni nódulos sospechosos. Superficies pleurales y pericardio sin alteraciones. Grandes vasos mediastínicos de trayecto y calibre normal. Corazón de tamaño normal. No se observan adenopatías mediastínicas ni hiliares. Pectum excavatum operado, se identifica rasgo de fractura con suturas metálicas en el tercio medio del cuerpo esternal, que determina una angulación de 34 º hacia anterior del extremo distal. El punto de menor distancia entre la cara anterior de las vértebras dorsales inferiores y la tabla interna del esternón era 92 mm previo a la cirugía, medido en el extremo distal del cuerpo esternal y determinaba compresión del ventrículo derecho y atrio izquierdo. Actualmente la distancia medida al mismo nivel es de 106 mm (índice de Haller de 2.9 versus 3,5) No se identifica lesiones óseas destructivas. Persiste sin cambios el tilt esternal y la leve incurvación escoliotica de convexidad izquierda. Aumento de volumen y densidad de las partes blandas de la pared torácica en la línea media. No se observa colecciones.

Impresión:
Pectus excavatum operado, con las características descritas. Resto del examen sin cambios.